TC de tórax
Hallazgos: Árbol tráqueo-bronquial principal permeable. Grandes vasos mediastínicos de trayecto y calibre normal. Pulmones bien insuflados. Densidades reticulares basal derecha que persiste en posición en prono. Nodulo solido en segmento superior del LID mide 4 mm, sin cambios. Imagen 96 Nodulo solido en basal lateral del LID mide 3,5 mm, sin cambios. Imagen 114 Nodulo solido basal lateral del LII mide 3,4 mm, sin cambios. Imagen 112 Nodulo solido plano en lóbulo medio de 6,3 mm. Imagen 92 No se observa derrame pleural. No se observa linfonodos mediastínicos aumentados de tamaño. Corazón de tamaño normal.
Impresión diagnóstica: Nódulos pulmonares de comportamiento benigno, pues permanecen sin cambios respecto a examen previo del 12/13/2011. No hay evidencia de diseminación toracica.